Hallazgos: Árbol traqueobronquial principal permeable. Pulmones adecuadamente insuflados, sin imágenes de condensación ni nódulos sospechosos. Diminutas imágenes calcificadas periféricas en lóbulo inferior izquierdo. Superficies pleurales y pericardio sin alteraciones. Corazón de tamaño normal. Grandes vasos mediastínicos de trayecto y calibre normales. Menor calibre de la vena yugular interna izquierda y desarrollo de circulación colateral mediastínica superior y de la pared torácica a derecha, hallazgos que sugieren secuelas de trombosis. No se observa linfonodos mediastínicos mayores de 10 mm. Esqueleto torácico sin lesiones agresivas. Espondilosis y osteocondrosis dorsal, con formación osteofítica hacia el canal raquídeo en el espacio intervertebral L1-L2. Pequeña hernia hiatal por deslizamiento y hernias diafragmáticas posteriores con contenido adiposo, sin signos de complicación.
Impresión: Seguimiento de cáncer de recto, sin evidencia de enfermedad neoplásica intratorácica. Pequeña hernia hiatal.